INFORME DE TC DE TÓRAX
HALLAZGOS: Aorta torácica de calibre y trayecto conservados. No se identifican signos de disección o dilatación aneurismática. Ateromatosis calcificada aórtica. Grandes vasos mediastínicos de trayecto normal. Tronco de la arteria pulmonar de 40 mm de diámetro. Aumento del calibre de ramas proximales de la arteria. Cavidad cardíacas derechas aumentada de tamaño. Pericardio sin alteraciones. Ateromatosis calcificada coronaria derecha e izquierda. No se identifica linfonodos mediastínicos aumentado de tamaño. Derrame pleural derecho. Árbol traqueo-bronquial principal permeable. Valoración en ventana pulmonar limitado por artefacto de movimiento. No se identifican imágenes de condensación ni nódulos sospechosos. Atelectasias subsegmentarias en lóbulo medio y en lóbulos inferiores. Parrilla costal sin lesiones traumáticas ni destructivas. Alambres de esternotomía continuos, sin fracturas.
IMPRESIÓN DIAGNÓSTICA: Signos de hipertensión pulmonar asociada a dilatación de las cavidades cardíacas derechas. Ateromatosis calcificada aortocoronario..